Hallazgos:
Vía aérea principal permeable. No se observa imágenes de condensación. Pequeño nódulo sólido 4 mm en el segmento apicoposterior del LSI (imagen 98). Finas bandas atelectásicas basales bilaterales. Superficies pleurales y pericardio sin alteraciones. Corazón de tamaño normal. Grandes vasos mediastínicos de trayecto y calibre normales, permeables. El tronco de la arteria pulmonar mide 26 mm. No se observan linfonodos mediastínicos mayores de 10 mm. No se identifica lesiones óseas traumáticas ni destructivas. Engrosamiento parietal esofágico de hasta 6 mm asociado a aumento de atenuación del tejido adiposo adyacente, más destacado en la mitad superior..

Impresión:
Signos de esofagitis.